INFORME DE TC DE TÓRAX

HALLAZGOS:
Árbol tráqueo-bronquial principal permeable. Calcificaciones en cartílagos traqueales y bronquiales. Enfisema centrolobulillar con predominio en lóbulos superiores. En el segmento basal posterior del LID se identifica masa pulmonar que se extiende a la pared costal, hasta la región de los músculos intercostales sin compromiso óseo. Mide 6,3 x 4,1 cm. En el parénquima adyacente existe foco de vidrio esmerilado que puede corresponder a sangramiento. Engrosamiento septal en el lóbulo inferior derecho sugerente de compromiso linfatico. En la región central del segmento apical del LSD se identifica una segunda masa de contornos lobulados, mide 32 x 27 mm, que determina obstrucción de bronquios segmentarios apical y posterior. Se ubica a 33 mm de la carina Bandas parenquimatosas de aspecto cicatricial en LSI. Leve derrame pleural derecho, no hemático y sin evidentes engrosamientos pleurales. Adenopatías mediastínicas paratraqueales y subcarinales, la de mayor tamaño se ubica en región paratraqueal inferior derecha, mide 19 mm. Adenopatía hiliares derechas de hasta 24 mm. Corazón de tamaño normal. Marcapaso unicameral con extremo distal de electrodo en ventrículo derecho. Vasos mediastinicos de trayecto y calibre normal. Extensa ateromatosis calcica aortica, troncos supraaorticos y coronarias.

IMPRESIÓN:
Masas pulmonares derechas de aspecto neoplásico, con signos de invasión focal de la pared torácica y hallazgos tomográficos sugerentes de compromiso linfático. Adenopatías mediastínicas e hiliares derechas. Leve enfisema pulmonar. Derrame pleural derecho leve. Extensa ateromatosis aortica y coronaria.